Informe de TC de tórax
Hallazgos: Vía aérea central permeable. No se observan focos de condensación ni nódulos pulmonares de aspecto sospechoso. Finas bandas atelectásicas del lóbulo medio y basal posterior izquierda. Superficies pleurales sin alteraciones. Se ha resuelto el derrame pleural izquierdo. Corazón de tamaño normal. No se observa derrame pericárdico. Grandes vasos mediastínicos de trayecto y calibre normales. No se observan adenopatías mediastínicas, hiliares ni axilares. Reservorio de quimioterapia subcutáneo pectoral derecho con extremo distal del catéter en vena cava superior. Esqueleto torácico sin lesiones óseas traumáticas ni destructivas evidentes.
Impresión diagnóstica: Estudio sin evidencia de diseminación intratorácica del primario conocido. Resolución del derrame pleural izquierdo.